DESCRIPCIÓN DE HALLAZGOS: Árbol traqueo-bronquial principal permeable. Múltiples opacidades en vidrio esmerilado, de distribución periférica y algunos de morfología redondeada que comprometen todos los lóbulos pulmonares Superficies pleurales y pericardio sin alteraciones. Corazón de tamaño normal. Grandes vasos mediastínicos de trayecto de calibre normal. Adenopatía paratraqueal superior derecha de 13 mm. No se observan lesiones óseas de aspecto agresivo.
IMPRESIÓN: Neumonía multifocal con patrón sugerente de COVID. Adenopatía paratraqueal superior derecha.